TC de tórax

Hallazgos:
Tráquea y bronquios principales permeables. Pulmones bien insuflados, sin imágenes de condensación. Pequeño nódulo de 5 mm en el segmento basal anterior del lóbulo inferior derecho (imagen 188). Superficies pleurales y pericardio sin alteraciones. Corazón de tamaño normal. Grandes vasos mediastínicos de trayecto y calibre normal. Adenopatías mediastínicas e hiliares bilaterales. Esqueleto torácico sin lesiones óseas traumáticas ni destructivas.

Impresión:
Adenopatías hiliares y mediastínicas bilaterales, compatible con Sarcoidosis. Pequeño nódulo pulmonar de naturaleza indeterminada.